TC DE TÓRAX

DESCRIPCIÓN DE HALLAZGOS:
Árbol traqueo-bronquial principal permeable. Pulmones adecuadamente insuflados, no han aparecido imágenes de condensación. Significativo aumento de tamaño del nódulo pulmonar en el segmento anterior del lóbulo superior derecho, en estudio previo media 3 mm y actualmente mide 13 mm de diámetro, además han aparecido otros 4 nódulos circundantes entre 3 y 7 mm de diámetro. Se observa estabilidad del nódulo pulmonar de 9 mm de diámetro en el segmento superior del lóbulo inferior derecho. Persiste el engrosamiento septal liso principalmente en los lóbulos superiores y en ambos lóbulos inferiores. Se observa la imagen quística subpleural de 16 mm en el LSD, sin cambios .Enfisema paraseptal escaso en el campo pulmonar derecho. Persisten las calcificaciones densas en el parénquima pulmonar del LID y en la superficie pleural ipsilateral, sin cambios. Leve derrame pleural bilateral. No se observa neumotórax. Endoprótesis en venas subclavia derecha y cava superior, con contenido hipodenso endoluminal. Corazón de tamaño normal. Se observa marcapasos en región pectoral izquierda con electrodo epicárdico en relación al VD. Grandes vasos mediastínicos de trayecto y calibre normales. Calcificaciones aórticas, coronarias y de troncos supraaórticos. Adenopatías mediastínicas e hiliar derecha de hasta 13 mm de diámetro. Esqueleto torácico no se observan lesiones de aspecto agresivo. Catéter de hemodiálisis infradiafragmático con extremo distal en vena cava superior El resto del estudio no ofrece nuevos hallazgos relevantes que consignar.

IMPRESIÓN:
Aumento de tamaño de nódulos pulmonares en el segmento anterior del lóbulo superior derecho, de aspecto neoplásico. Adenopatías mediastínicas e hiliar derecha. Leve derrame pleural bilateral. Ateromatosis aórtica, coronaria y en troncos supraaórticos. Resto sin cambios.